TC de tórax
Descripción de hallazgos: Vía aérea principal permeable. Nódulo sólido de 3 mm. en segmento apico-posterior (img. 37). Fibrosis cortical periosteofitos en el segmento basal medial del lóbulo inferior derecho, caracterizado por retículo y bronquiolectasias por tracción. No se observa derrame pleural. Superficies pleurales y pericárdicas sin alteraciones. Corazón de tamaño normal. Grandes vasos mediastínicos de trayecto y calibre normal. El tronco de la arteria pulmonar mide 24 mm. y la aorta ascendente mide 31 mm. Pequeñas placas puntiformes en el arco aórtico y en la unión sino tubular. No se observan linfonodos mediastínicos de más de 10 mm de diámetro. Esqueleto óseo sin alteraciones destructivas.
Impresión: Pequeñas placas puntiformes de ateromatosis aórtica. Pequeño nódulo sólido de naturaleza indeterminada en el lóbulo superior izquierdo.